TC DE TÓRAX
DESCRIPCIÓN DE HALLAZGOS: Vía aérea principal permeable. Leve ascenso del hemidiafragma derecho. No se observa imágenes de condensación. Atelectasias subsegmentarias en los lóbulos inferiores. Tenue opacidad periférica en el segmento apicoposterior del lóbulo superior izquierdo, inespecífica. No se observa derrame pleural ni neumotórax. Grandes vasos mediastínicos de trayecto y calibre conservados, con placas de ateroma parietales aórticas parcialmente calcificadas. Corazón de tamaño normal. No se observan linfonodos mediastínicos ni hiliares aumentados de tamaño. Pequeña hernia hiatal por deslizamiento.
IMPRESIÓN: Ateromatosis cálcica aórtica. Pequeña hernia hiatal por deslizamiento.